TC de tórax

Hallazgos:
Vía aérea central permeable. No se observa focos de condensación ni nódulos sospechosos. Finas bandas atelectásicas bibasales, de predominio a derecha. Derrame pleural laminar a derecha, no visualizado en estudio previo. Corazón de tamaño normal. No se observa derrame pericárdico. Grandes vasos mediastínicos de calibre y trayecto normales. Se identifican pequeñas adenopatías paracardíacas derechas de hasta 7 mm, de mayor tamaño respecto a estudio previo y otras en la cadena mamaria interna derecha a la altura del arco aórtico. No se observa lesiones óseas traumáticas ni infiltrativas evidentes en este torácico. Espondilosis dorsal. Nódulo sólido en el plano adiposo subcutáneo profundo de la región pectoral derecha, paraesternal, a la altura de la apófisis xifoides, que previamente medía 3 mm y actualmente mide 6 mm.

Impresión:
Aumento de tamaño de las adenopatías paracardíacas derechas y en la cadena mamaria interna derecha. Aparición de derrame pleural laminar derecho. Nódulo subcutáneo profundo pectoral derecho, de mayor tamaño, inespecífico.